Tomografía computada de tórax

Descripción de hallazgos:
Artefacto de movimiento y adquisición en espiración. Adecuado contraste de arterias pulmonares y ramas principales. No se observa defectos de llene sugerentes de trombos. El tronco de la arteria pulmonar mide aproximadamente 29 mm. El corazón de tamaño conservado, con una relación VD/VI menor de 1. Leve derrame pericárdico. Aorta torácica permeable de calibre conservado, con algunas placas de ateroma parcialmente calcificadas parietales. Elongación de troncos supraaórticos. Linfonodos cervicales, mediastínicos, hiliares, retrocrurales y retroperitoenales bilaterales aumentados de tamaño, conformando algunos conglomerados en la región paratraqueal inferior derecha y subcarinal, este último en continuidad con los linfonodos del hilio pulmonar izquierdo, mide aproximadamente 84 x 39 mm. Vía aérea central permeable. Enfisema leve paraseptal y centrolobulillar bilateral. Opacidades en vidrio esmerilado pulmonares difusas bilaterales asociadas a engrosamiento septal, pueden ser por hipoventilación. Pequeños focos de condensación periféricos en los lóbulos inferiores. Nódulos pulmonares subpleurales y paracisurales bilaterales de hasta 8 mm. No se observa derrame pleural ni neumotórax. Las imagenes del abdomen superior muestran esplenomegalia.

Impresión:
Examen sin evidencias de tromboembolismo pulmonar. Adenopatías cervicales, mediastínicas, hiliares y retroperitoneales bilaterales, algunas dispuestas en conglomerados, asociado a esplenomegalia, sugerentes de síndrome linfoproliferativo. Focos de condensación en lóbulos inferiores. Signos de edema pulmonar. Leve derrame pericárdico. Nódulos pulmonares bilaterales de naturaleza indeterminada. Ateromatosis cálcica aórtica.